TC de tórax

Hallazgos:
Tráquea y bronquios principales permeables. No se observa focos de condensación. Persisten los nódulos sólidos menores de 4 mm en el segmento lingular inferior (imagen 170) y en el segmento basal posterior del lóbulo inferior derecho (imagen 277), sin cambios. Nódulo mixto de 20 mm con componente sólido de 8 mm en el segmento lingular inferior (imagen 209), que no estaba presente en estudio previo. No hay presencia de derrame pleural. Grandes vasos mediastínicos de calibre y trayecto normal. Corazón de tamaño normal. No se aprecia linfonodos mayores de 10 mm. Remanente tímico en mediastino anterior. Esqueleto torácico sin lesiones traumáticas ni infiltrativas.

Impresión:
Nódulo mixto nuevo del LSI, de naturaleza indeterminada, se sugiere control precoz con TC Tórax sin contraste (6 a 8 semanas). Nódulos sólidos pequeños, estables respecto a estudio previo.